TOMOGRAFÍA COMPUTADA DE TÓRAX
HALLAZGOS: Árbol tráqueo-bronquial principal permeable. Tubo traqueal a 30 mm de la carina. Disminución de la atelectasia del lóbulo inferior derecho, comprometiendo actualmente los segmentos basales y resolución de la atelectasia del lóbulo medio. Leve disminución de la atelectasia del lóbulo inferior izquierdo. No se identifica nódulos sospechosos. Persiste el leve derrame pleural izquierdo y moderado a derecha, de similar cuantía. Grandes vasos mediastínicos de calibre y trayecto normales. Extensa ateromatosis cálcica aórticas, en vasos supraaórticos y arterias coronarias. Corazón con aumento de tamaño de las aurículas. Leve cantidad de líquido pericárdico. No se observa linfonodos mediastínicos aumentados de tamaño. Acuñamiento del cuerpo vertebral T9. No se observa otras lesiones óseas traumáticas ni infiltrativas. Tiroides aumentada de tamaño en forma difusa, con pequeños nódulos hipodensos y calcificaciones. Línea venosa yugular derecha con extremo distal en vena cava superior, sin cambios. Sonda enteral avanzada a abdomen.
IMPRESIÓN: Diminución de las atelectasias bilaterales. Persiste derrame pleural bilateral. Resto sin cambios significativos.